Tomografía computada de tórax
Hallazgos: Vía aérea principal permeable. Atelectasia crónica de ápices pulmonares, con bronquiectasias cilíndricas y quísticas e impactaciones mucosas, algunas de ellas calcificadas. Bronquiectasias varicosas y quísticas bilaterales, principalmente en língula y lóbulo inferior izquierdo, con contenido endoluminal. Opacidades en vidrio esmerilado peribroncovasculares que comprometen los segmentos anterior del lóbulo superior derecho, língula y lateral del lóbulo medio. No se observan focos de condensación ni nódulos sospechosos. Enfisema paraseptal leve y centrolobulillar en trazas. Atelectasias en lóbulos inferiores. Superficies pleurales y pericardio sin alteraciones. Grandes vasos mediastínicos de calibre conservado. Corazón de tamaño normal. Ateromatosis coronaria y aórtica. Engrosamiento parietal focal circunferencial del tercio distal del esófago de hasta 20 mm, que presenta un claro plano de clivaje con estructuras adyacentes y determina dilatación esofágica proximal, con contenido líquido. No se observan linfonodos mediastínicos aumentado de tamaño. Nódulo tiroideo izquierdo. Sin lesiones óseas de carácter infiltrativo.
Impresión: Engrosamiento parietal esofágico distal de aspecto neoplásico. Bronquiectasias bilaterales. Focos de vidrio esmerilado bilaterales de aspecto inflamatorio, entre las posibilidades diagnósticas considerar aspiración. Enfisema pulmonar. Ateromatosis coronaria y aórtica. Nódulo tiroideo izquierdo.